Informe de TC de tórax

Hallazgos:
Tráquea y bronquios principales permeables. Se obtuvo adecuada representación del territorio aórtico y sus ramas mediante la inyección de medio de contraste yodado. Se demuestra áreas de engrosamiento parietal de la aorta, no espontáneamente hiperdenso, y con realce tras la administración de contraste, presentes en la aorta ascendente, el arco, y la aorta abdominal proximal, no disminuye significativamente el calibre de la aorta, y alcanza un espesor de aproximadamente 5 mm. En el parénquima pulmonar no se observa áreas de condensación, lesiones cavitadas ni signos de enfermedad pulmonar intersticial. El diámetro de la aorta ascendente es de 2.7, en el arco 2.1, la aorta descendente torácica 2 cm., hay una leve estenosis de la aorta abdominal proximal, con discreta dilatación a nivel infrarrenal no aneurismática. No se observa de flap de disección ni colecciones de contraste intramurales. Estenosis significativa, larga, que compromete el tercio proximal de la arteria carótida común derecha, leve estenosis de carótida común izquierda. El tronco celíaco se ve moderadamente estenótico en su origen, con dilatación post estenótica de las ramas hepática y esplénica las cuales se ven ampliamente permeables. La arteria mesentérica superior presenta una estenosis leve a moderada con dilatación post estenótica a nivel de su origen. Ambas arterias renales permeables, de calibre normal, sin estenosis ni áreas de dilatación. El parenquimograma del hígado, el bazo y los riñones es homogéneo y simétrico sin áreas de isquemia, incidentalmente se ve un nódulo hipodenso de la corteza renal izquierda compatible con angiomiolipoma de 7 mm.

Impresión:
Engrosamientos segmentarios de la aorta y sus ramas principales, con áreas de estenosis y dilatación alternadas, muy sugerente de arteritis de Takayasu. Estenosis significativa del origen de la carótida común derecha. Estenosis moderada del origen del tronco celíaco y de la arteria mesentérica superior, con adecuada permeabilidad a distal.